Informe de TC de tórax

Hallazgos:
Árbol traqueo-bronquial principal permeable, con algunas secreciones en bronquio fuente derecho y vía aérea distal. No se observa focos de condensación. Pequeño nódulo subsólido de 5 mm en el segmento anterior del lóbulo superior izquierdo, inespecífico. Banda atelectásica en el lóbulo medio. Superficies pleurales y pericardio sin alteraciones. Corazón de tamaño normal. Grandes vasos mediastínicos de trayecto y calibre normales. No se observan linfonodos Sin evidencia de lesiones destructivas óseas. Algunos cambios degenerativos multisegmentarios. Secuelas de fracturas costales anteriores. Hernia hiatal por deslizamiento.

Impresión:
Examen sin evidencias de diseminación de primario conocido en el tórax. Hernia hiatal.